TC DE TÓRAX

HALLAZGOS:
Se obtiene contraste moderado de la arteria pulmonar y sus ramas. No se observa defectos de llene sugerente de trombo. Como variante anatómica se observa vena cava izquierda persistente. El tronco de la arteria pulmonar se observa de calibre normal. Relación ventrículo derecho - ventrículo izquierdo menor a 1. Banda atelectásica basal izquierda. Se observa otras finas bandas atelectásicas en língula. Arbol tráqueo bronquial principal permeable.

IMPRESIÓN:
Examen negativo para tromboembolismo pulmonar.